Tomografía computada de tórax

Hallazgos:
Vía aérea principal permeable. Focos de relleno alveolar peribroncovasculares y periféricos, de distribución parcheada bilaterales, mayores en los lóbulos superiores. Derrame pleural bilateral moderado, mayor a derecha. Grandes vasos mediastínicos de calibre conservado. Calcificaciones parietales aórticas y en troncos supraaórticos, con leve compromiso de la raíz aórtica y sin calcificaciones significativas en la aorta ascendente. Corazón de tamaño conservado. Calcificaciones coronarias. Leve cantidad de líquido pericárdico. No se observa adenopatías mediastínicas. Esqueleto torácico sin lesiones infiltrativas.

Impresión:
Derrame pleural bilateral moderado. Focos de relleno alveolar bilaterales, que pueden ser de origen inflamatorio o congestivo. Ateromatosis aortocoronaria.